TC de tórax

Descripción de hallazgos:
Tráquea y bronquios permeables, de calibre conservado. En el segmento superior del lóbulo inferior izquierdo se observa una masa periférica de aspecto neoplásico que mide 3,5 x 3,2 cm, de contornos lobulados, irregulares, que se apoya sobre la superficie pleural. Al uso de contraste endovenoso esta masa es heterogénea con áreas centrales de menor densidad que podrían corresponder a necrosis. La pared torácica adyacente no muestra signos de invasión. En el resto del parénquima pulmonar destaca enfisema de predominio paraseptal mayor en las regiones superiores de ambos pulmones. Bandas lineales de aspecto atelectásico basal bilateral. Grandes vasos de calibre conservado. No se observan imágenes de tromboembolismo. En la arteria para el lóbulo inferior izquierdo se observa leve deformación del contorno que se relaciona con la presencia de abundantes adenopatías hiliares. La alteración sugiere invasión vascular a este nivel. No se observan adenopatías mediastínicas. Aorta de calibre conservado. Placa de ateroma en el origen de la arteria subclavia izquierda de 16 mm de longitud con estenosis significativa. Nódulo suprarrenal izquierdo con densidad de partes blandas de 19 mm de diámetro. Lesión lítica del cuerpo vertebral de T12, expansiva, que se extiende hacia los planos paravertebrales e invade parcialmente el canal raquídeo compatible con metástasis.

Impresión:
Masa pulmonar izquierda de aspecto neoplásico asociado a adenopatías hiliares ipsi laterales. Signos de invasión parcial de arteria para el lóbulo inferior izquierdo. Metástasis del cuerpo vertebral de T12. Nódulo suprarrenal izquierdo. Enfisema pulmonar. Estenosis significativa de arteria subclavia izquierda en su origen.